HALLAZGOS:
Árbol tráqueo bronquial principal permeable. Se observan algunos tapones mucosos en bronquios sub segmentarios del lóbulo medio y LSI. Algunas bonquiectasias cilíndricas y bronquioloectasias que predominan en la base pulmonar derecha. No se observa foco de condensación. Nódulos pulmonares derechos en LSD y LII (imágenes 146, 232) de 3 mm, sin cambios. Nódulo pulmonar basal derecho calcificado de 4mm (imágen 258), benigno, sin cambios. Se ha hecho visible nódulo pulmonar sólido de 3 mm en el segmento basal medial del LID, adyacente a la superficie pleural diafragmática (imagen 259). Nódulos en el LSI y segmento superior del LII (imágenes 62 y 94), el mayor de ellos en el LII de 7 mm, ambos sin cambios. Bandas parenquimatosas en ambos lóbulos inferiores, de aspecto cicatricial, sin cambios. Superficies pleurales y pericárdica sin alteraciones. Corazón de tamaño normal. Grandes vasos mediastínicos de trayecto y calibre conservados, el tronco de la arteria pulmonar mide 27mm. Ateromatosis se vasos supra aórticos, aorta y arterias coronarias. Algunos linfonodos mediastínicos calcificados, de tamaño normal, sin cambios. Esqueleto óseo torácico sin lesiones de aspecto traumático ni infiltrativo. Incurvación escoliótica de columna dorsolumbar. Glándula tiroides de tamaño aumentado y con nódulos, de leve mayor tamaño que estudio previo.

IMPRESIÓN DIAGNÓSTICA:
Pequeño nódulo pulmonar basal derecho que no era evidente en estudio previo. Los otros nódulos pulmonares sin cambios. Bronquiectasias y bronquioloectasias bilaterales. Bocio multinodular. Ateromatosis de vasos supra aórticos y aortocoronaria.